TC DE TÓRAX

HALLAZGOS:
Examen técnicamente adecuado, con buena opacificación de la arteria pulmonar y sus ramas. Defectos de llene centrales compatibles con trombos a nivel de la arteria lobar inferior derecha, con extensión ramas segmentarias y subsegmentarias. También se observa defectos de llene en ramas del segmento anterior de lóbulo superior izquierdo y subsegmentarias basales izquierdas. El tronco de la arteria pulmonar presenta un diámetro de 26 mm. Cámaras cardíacas de tamaño conservado, con relación VD / VI menor a 1. Pericardio sin alteraciones. La aorta torácica presenta calibre y trayecto conservado, con algunas calcificaciones parietales. Linfonodo paratraqueal inferior derecho de 10 mm. Árbol tráqueo-bronquial principal permeable. Impactaciones mucosas en vía aérea distal y engrosamiento de las paredes bronquiales. No se observa focos de condensación. Densidades micronodulares centrolobulillares mal definidas en lóbulos superiores y lóbulo inferior derecho. Tenue retículo subpleural principalmente en lóbulos superiores. No se observa nódulos pulmonares sospechosos, No se observa derrame pleural. Leve engrosamiento pleural apical bilateral. Imagen quística aislada de 14 mm, ubicada en segmento anterior del lóbulo superior izquierdo, inespecífica. Esqueleto torácico sin lesiones traumáticas ni infiltrativas evidentes. Dilatación de la vía biliar intra y extrahepática asociada a aerobilia. Colección liquida en el lecho vesicular de aproximadamente 27 x 30 mm asociada a discretos cambios inflamatorios del tejido adiposo perihepático.

IMPRESIÓN:
Tromboembolismo pulmonar de aspecto agudo lobar y segmentario bilateral, sin signos de sobrecarga ventricular derecha. Algunos signos inflamatorios de la vía aérea distal. Incipientes cambios fibróticos pulmonares bilaterales. Colección líquida del lecho vesicular, leve dilatación de la vía biliar y aerobilia, posiblemente en contexto post-quirúrgico. Ateromatosis aórtica.